Tomografía computada de tórax

Hallazgos:
Vía aérea principal permeable. No se observan focos de condensación. Algunos nódulos pulmonares bilaterales menores de 3 mm, aislados. Imagen quística de 5 mm en lóbulo inferior izquierdo. No se observan elementos de fibrosis. Grandes vasos mediastínicos de calibre conservado. Corazón de tamaño normal. Múltiples adenopatías mediastínicas paratraqueales superiores e inferiores bilaterales, prevasculares, subaórticas, subcarinales e hiliares bilaterales, las de mayor tamaño en la región subcarinal de hasta 32 mm, que no han variado de tamaño respecto a estudio previo. Algunos linfonodos retroperitoneales levemente aumentados de tamaño.

Impresión:
Adenopatías mediastínicas e hiliares bilaterales, que no han variado respecto a estudios previos compatible con sarcoidosis.